TC DE TÓRAX

HALLAZGOS:
Árbol tráqueo-bronquial principal permeable. Grandes vasos mediastínicos de trayecto y calibre normal. Catéter de quimioterapia con su extremo distal en vena cava superior. Nódulos pulmonares bilaterales, algunos adosados a la superficie pleural, con aspecto de linfonodos y otros periféricos, todos estables con respecto a examen previo. El mayor mide 6 mm y se ubica en el lóbulo inferior derecho. Discreto aumento de calibre de estructuras vasculares pulmonares periféricas en ambos lóbulos inferiores No se observa derrame pleural. No se observa linfonodos mediastínicos aumentados de tamaño. Corazón de tamaño normal. Pequeños nodulos hipodensos en la glándula tiroidea, sin cambios.

IMPRESIÓN:
Pequeños nodulos pulmonares estables en tamaño, la mayoría de ellos con aspecto de linfonodos intrapulmonares.